TOMOGRAFÍA COMPUTADA DE TÓRAX

DESCRIPCIÓN DE HALLAZGOS:
Árbol traqueo-bronquial principal permeable. Bronquiectasia del segmento superior del lóbulo inferior derecho, bronquiectasias lóbulo superior izquierdo de predominio en el en el segmento ápico posterior, y en el lóbulo inferior izquierdo, de morfología varicosa, en relación a imágenes lineales residuales de distribución subpleural, asociado a engrosamiento bronquial y nódulos que impresionan de impactación mucosa y árbol en brote a izquierda. Reexpansión pulmonar derecha compensatoria a disminución de volumen contralateral. No se identifican imágenes de condensación. Superficies pleurales y pericardio sin alteraciones. Corazón de tamaño normal. Grandes vasos mediastínicos de trayecto y calibre normales. No se observan linfonodos mediastínicos aumentados de tamaño. Esqueleto torácico sin lesiones traumáticas ni infiltrativas evidentes.

IMPRESIÓN DIAGNÓSTICA:
Enfermedad de la vía aérea caracterizada por bronquiectasias bilaterales, con signos de bronquiolitis infecciosa en a izquierda. Pueden corresponder a secuelas de TBC. Controlar.